TC de tórax
Hallazgos: Árbol tráqueo-bronquial principal permeable. Las opacidades de relleno alveolar bilaterales prácticamente han desaparecido, persistiendo algunos focos parenquimatosos en lóbulo medio, língula y la periferia de los lóbulos inferiores. Patrón de atenuación en mosaico bilateral. Leve engrosamiento septal y del intersticio axial bilateral. Nódulos pulmonares bilaterales de hasta 5 mm, gran parte de ellos calcificados. Derrame pleural bilateral de leve cuantía, que a izquierda ha disminuido significativamente en relación al estudio previo. No se observa neumotórax. Catéter pigtail ingresando por el séptimo espacio intercostal izquierdo, con extremo distal el aspecto anteroinferior del espacio pleural ipsilateral. Tronco de la arteria pulmonar mide 30 mm, sin cambios. Placas de ateroma parcialmente calcificadas en aorta y troncos supraaórticos. Corazón de tamaño aumentado, con líquido pericárdico de leve menor cuantía. La dilatación aneurismática septoapical del ventrículo izquierdo presenta actualmente un defecto de llene luminal sugerente de trombo. Extensas calcificaciones en arterias coronarias. Signos de cirugía de revascularización miocárdica. Linfonodos mediastínicos levemente aumentados de tamaño, sin cambios. Asas de sutura metálica de esternotomía sin evidencia de fracturas. Fracturas costales bilaterales de aspecto antiguo.
Impresión diagnóstica: Pequeños focos de relleno alveolar bilaterales de menor cuantía que exámenes previos. Derrame pleural bilateral leve, con disminución a izquierda. Dilatación aneurismática septoapical del ventrículo izquierdo con trombosis parcial de su lumen. Algunos signos de hipertensión pulmonar. Derrame pericárdico de leve menor cuantía. Resto de examen sin cambios significativos.